Tomografía computada de tórax

Descripción de hallazgos:
Artefacto por movimiento respiratorio y cardíaco, que degrada la calidad estudio. Adecuado contraste de la arteria pulmonar y ramas principales. No se observa defectos de llene sugerentes de trombos. Tronco arterial pulmonar de calibre normal. Cámaras cardíacas de tamaño conservado, con relación VD/VI menor de 1. No se observa derrame pericárdico. Aorta torácica permeable y de calibre conservado, con placas de ateroma parietales parcialmente calcificadas. Linfonodos mediastínicos de tamaño normal. Vía aérea principal permeable. Atelectasia parcial de los lóbulos inferiores, mayor a izquierda. Leve derrame pleural izquierdo. No se observa neumotórax. No se observa nódulos pulmonares sospechosos. Leve enfisema pulmonar de predominio paraseptal. Esqueleto torácico sin lesiones destructivas. Leve cantidad de líquido intraabdominal subfrénico izquierdo. Contenido hiperdenso en el lumen vesicular.

Impresión:
Sin evidencias de tromboembolismo pulmonar. Leve derrame pleural izquierdo. Atelectasia bibasales. Enfisema pulmonar. Ateromatosis aórtica.